Hallazgos: Traquea y bronquios principales permeables. En la región medial del segmento basal posterior del LII se observa área mal definida, de aproximadamente 6 x 4 x3 cm, caracterizada por distorsión de la arquitectura pulmonar, con bronquiectasias quisticas de paredes levemente engrosadas, no comunicadas al árbol bronquial, cuya irrigación arterial sistémica es a través de una rama de la aorta descendente, vaso que mide aproximadamente 7 mm. y tiene trombo mural, el drenaje venoso es a través de ramas de la vena pulmonar inferior izquierda. No se observan focos de condensación ni nodulos. Vasos mediastínicos de calibre normal. No se observan linfonodos mediastínicos, hiliares ni parietales aumentados de tamaño. Corazón de tamaño normal. No se observa derrames pleural ni pericardico. Estructura ósea sin hallazgos significativos.
Impresión: Hallazgos compatibles con secuestro intralobar izquierdo.